TC de tórax
Antecedentes: Anemia estudio. Obs neoplasia oculta.
Hallazgos: Tráquea y bronquios permeables. No se observan focos de condensación. Opacidad nodular alargada de 10 mm en el lóbulo inferior derecho (imagen 130). Opacidades hipoventilatorias posteriores derechas. Imágenes lineales y nodulares en el segmento posterior del lóbulo superior derecho que impresionan corresponder a impactación mucosa de la vía aérea distal. Leve enfisema pulmonar centrolobulillar en las regiones superiores Mínimo derrame pleural derecho. Arteria pulmonar de calibre conservado. Aorta torácica trayecto y calibre normal. Placas de calcio en la pared aórtica y escasas en el territorio coronario izquierdo. Corazón de tamaño normal. Disminución de la densidad sanguínea secundario a anemia. Linfonodos cervicales inferiores y axilares normales. Estructura ósea sin lesiones destructivas o infiltrativas.
Impresión: Opacidad nodular en el lóbulo inferior derecho, inespecífica. Leve enfisema pulmonar. Mínimo derrame pleural derecho. Aterosclerosis aórtica y coronaria.